TC de tórax

Descripción de hallazgos:
Árbol traqueo-bronquial principal permeable. Pulmones sin imágenes de condensación. Nódulo subpleural izquierdo en el segmento apicoposterior del lóbulo superior, de 9 mm (imagen 166). Nódulo pulmonar sólido subpleural en el segmento lateral del lóbulo medio, mide 6 mm (imagen 175). Superficies pleurales y pericardio sin alteraciones. Corazón de tamaño normal. Calcificaciones coronarias. El tronco arteria pulmonar mide 32 mm. No se observa linfonodos mediastínicos aumentados de tamaño. Esqueleto torácico sin lesiones evidentes. Leve espondilosis dorsal.

Impresión diagnóstica:
Nódulos pulmonares bilaterales de naturaleza indeterminada. Calcificaciones coronarias. Dilatación del tronco de la arteria pulmonar.